Tomografía computada de tórax

Hallazgos:
Defecto de llene aislado en arteria para el segmento basal antero medial del lóbulo inferior izquierdo compatible con tromboembolismo. El resto de las estructuras vasculares pulmonares no presentan defectos de llene. El tronco de la arteria pulmonar principal mide 29 mm. Corazón de tamaño normal. La relación VD/VI es menor de 1. Linfonodos mediastínicos sin alteraciones. Leve a moderado derrame pleural bilateral. Condensación atelectásica en ambos lóbulos inferiores asociado al derrame. Tubo traqueal bien situado. No se observan nódulos pulmonares. En los cortes de extremidades inferiores no se observan signos de trombosis.

Impresión:
Hallazgos compatibles con tromboembolismo pulmonar segmentario sin signos de sobrecarga ventricular derecha. Derrame pleural bilateral moderado. Condensación en ambos lóbulos inferiores asociado al derrame.